TOMOGRAFÍA COMPUTADA DE TÓRAX
HALLAZGOS: Arbol traqueo-bronquial principal permeable. Pulmones sin imágenes de condensación. No se observan nódulos pulmonares mayores a 4 mm. Superficies pleurales y mediastínicas sin alteraciones. Corazón de tamaño normal. Grandes vasos mediastínicos de trayecto y calibre normales. Reservorio de quimioterapia en el plano subcutáneo de la pared torácica superior izquierda con catéter con su extremo distal en vena cava superior. No se observan linfonodos mediastínicos aumentados de tamaño. El compromiso óseo osteolítico y el acuñamiento vertebral persiste sin cambios respecto a estudio previo.
IMPRESIÓN DIAGNÓSTICA: Compromiso óseo difuso de similar magnitud respecto a estudio previo.